Informe de TC de tórax
Hallazgos: Tráquea y bronquios principales permeables. Grandes vasos mediastínicos de trayecto normal. Aumento de calibre de la aorta ascendente, mide 41 mm. La arteria pulmonar mide 26 mm. Placas ateromatosas parietales calcificadas en aorta descendente y vasos supraaórticos. Algunos nódulos con calcificaciones, benignos, el mayor de 7 mm en el segmento basal posterior izquierdo. Persisten las opacidades reticulares de distribución predominantemente basal y periférica, asociado a la presencia de áreas de opacidad en vidrio esmerilado, bronquiectasias por tracción en lóbulos inferiores y lóbulo superior izquierdo, de leve menor cuantía al comparar con examen previo. No se observa panalización. También persiste el patrón de atenuación en mosaico pulmonar bilateral. No se observa derrame pleural. Linfonodos mediastínicos de tamaño normal. Linfonodo subcarinal calcificado. Corazón de tamaño normal. Pequeña hernia hiatal por deslizamiento. Incurvación escoliótica y cambios degenerativos en columna tóraco-lumbar. Secuelas de fracturas de arcos costales anteriores derechos.
Impresión: Control de enfermedad pulmonar intersticial con fibrosis, inconsistente con UIP, que por sus características puede corresponder a neumonía por hipersensibilidad, con discretos signos de regresión. Ateromatosis aórtica y de vasos supraaórticos. Dilatación de la aorta ascendente. Hernia hiatal.